TC de tórax

Hallazgos:
Sonda enteral con extremo distal en cavidad gástrica. Catéter yugular derecho, con etxremo distal en aurícula derecha. Árbol traqueo-bronquial principal permeable. Secreciones en el lumen de la tráquea, bronquio fuente y bronquios lobares derechos. Opacidades en vidrio esmerilado peribroncovasculares multifocales en LSD, segmento superior del LID, LM y segmento apicoposterior del LSI. Opacidades lineales apicales derechas, de aspecto cicatricial. Atelectasia parcial del LM y lóbulos inferiores. Leve derrame pleural bilateral. Corazón de tamaño normal. Pericardio sin alteraciones. Grandes vasos mediastínicos de trayecto y calibre normales. No se observan linfonodos mediastínicos aumentados de tamaño. Espondilosis dorsal baja.

Impresión:
Opacidades pulmonares en vidrio esmerilado, de predominio derecho, de aspecto inflamatorio- infeccioso. Leve derrame pleural bilateral..